Hallazgos: Vía aérea principal permeable. No se observa foco de condensación. En el segmento posterior del lóbulo superior derecho persisten las opacidades nodulares centrolobulillares y las bronquiectasias cilíndricas sin cambios. Opacidades reticulares y bronquiectasias por tracción en las regiones basales de ambos pulmones, sin variación. No se identifica panal. Cambios post quirúrgicos de lobectomía superior izquierda, no se observa masas adyacentes. Ha aparecido un pequeño nódulo de 3 mm en el segmento basal lateral del lóbulo inferior izquierdo (imagen 168). Nódulo sólido paracisural de 5 mm (imagen 146) sin cambios. Nódulos en el borde pericárdico del lóbulo inferior izquierdo de hasta 6 mm sin cambios (imágenes 106 y 152). Pequeño nódulo en el borde pericárdico del lóbulo inferior izquierdo de 5 mm no visto en estudios previos (imagen 196). Superficies pleurales sin alteraciones. No se observa derrame pericárdico. Corazón de tamaño normal. Calcificaciones en arterias coronarias. Adenopatías hiliares derechas, paratraqueal inferior derecha y subaórtica de hasta 13 mm, todas sin variaciones significativas. Vasos mediastínicos de calibre y trayecto habituales. Ateromatosis cálcica aórtica y de vasos supraaórticos. En el cuerpo vertebral L2 se observa imagen esclerótica de 13 mm (previamente medía 5 mm). Bocio multinodular con extensión intratorácica sin cambios significativos.
Impresión: Control de cáncer pulmonar operado. Han aparecido pequeños nódulos pulmonares izquierdos, de naturaleza indeterminada. Lesión esclerótica en la vértebra L2 de mayor tamaño. Persisten signos inflamatorios de la vía aérea pequeña en el lóbulo superior derecho. Adenopatías mediastínicas sin cambios. Resto del examen sin variaciones significativas.